Tomografía computada de tórax
Descripción de hallazgos: Examen limitado por artefactos de movimiento respiratorio, en estas condiciones: La tráquea y los bronquios principales se observan permeables, hay un leve compromiso intersticial inespecífico en ambos campos pulmonares caracterizados por opacidad reticular y algunas bronquiolectasias por tracción, de distribución preferente cortical y en lóbulos inferiores. Opacidad triangular adyacente a la cisura menor, de aproximadamente 9 mm. Engrosamiento difuso de las paredes bronquiales, sin evidencia de lesiones focalizadas endoluminales. Aorta torácica con calcificación moderada de la cara superior del arco aórtico, no hay calcificaciones en la aorta ascendente. La aorta descendente presenta calcificación leve. No se observa dilataciones aneurismáticas de la aorta. Extensa calcificación de las arterias coronarias. Derrame pericárdico laminar, no se demuestra calcificaciones del pericardio.
Impresión: Alteración pulmonar intersticial asociada a discreta alteración difusa de la vía aérea. Ateromatosis calcificada moderada del arco aórtico y aorta descendente. Opacidad triangular paracisural derecha, que podría ser residual, se sugiere controlar con tomografía no contrastada en 3 a 6 meses. Extensa enfermedad ateromatosa calcificada coronaria. Leve derrame pericárdico y leve derrame pleural derecho.